HALLAZGOS:
Árbol traqueo-bronquial principal permeable. Leve engrosamiento de las paredes bronquiales, predominante a derecha. Pulmones con áreas de tenue vidrio esmerilado peribroncovascular y centroacinar, mayor a derecha, de distribución media e inferior. No se identifica nódulos de carácter sospechoso. Pequeño nódulo calcificado apicoposterior del lóbulo superior izquierdo. Leve enfisema pulmonar paraseptal. Superficies pleurales y pericardio sin alteraciones. Corazón de tamaño aumentado, por dilatación del VI. Calcificaciones en arterias coronarias. Grandes vasos mediastínicos de trayecto y calibre normales. Extensa ateromatosis aórtica, placas de superficie irregular en el aspecto posterior de la aorta descendente. No se observa adenopatías mediastínicas. Algunos linfonodos hiliares derechos de hasta 10 mm.. Esqueleto torácico sin lesiones agresivas. Ginecomastia izquierda.

IMPRESIÓN:
Examen sin evidencia de neoplasia torácica. Tenue vidrio esmerilado y opacidades centrolobulillares bilaterales, que pueden ser de origen inflamatorio. Ateromatosis aórtica y coronaria. Dilatación ventricular izquierda. Leve enfisema pulmonar.